Hallazgos:
Vía aérea principal permeable. No se observa imágenes de condensación. No se observa derrame pleural ni neumotórax. Grandes vasos mediastínicos de trayecto y calibre normales. Corazón de tamaño normal. Leve cantidad de líquido pericárdico. No se identifican linfonodos mediastínicos mayores de 10 mm.

Impresión:
Examen sin hallazgos significativos.